Antecedente clínico de obs enfermedad pulmonar intersticial difusa. Hallazgos. Tráquea y bronquios de calibre normal, permeables. Engrosamiento intersticial periférico, con bronquiolectasias y elementos de fibrosis predominante en ambas bases pulmonares. Se observan múltiples calcificaciones dendritiformes asociado a áreas de fibrosis bibasales. No se visualizan áreas de panalización. No se identifican áreas de condensación ni lesiones nodulares pulmonares. No se observa derrame pleural. Corazón de tamaño normal. Arteria pulmonar de calibre conservado. Aorta de calibre normal, con placas de ateromas calcificadas en el cayado. Tronco vasculares supraaórticos de calibres normales. No se identifican adenopatías en mediastino. Pequeña hernia hiatal por deslizamiento. No se identifican lesiones óseas destructivas degenerativos de la columna dorsal. Lesión hipodensa hepática izquierda. Mide 9 mm.
Impresión diagnóstica: Enfermedad pulmonar intersticial fibrosante, de predominio en ambas bases pulmonares. Patrón probable UIP. Leve ateromatosis aórtica. Pequeña hernia hiatal